TC de tórax

Hallazgos:
Examen técnicamente adecuado, con buena opacificación del tronco arteria pulmonar y sus ramas. Defectos de llenado central que dilatan levemente la arteria para los segmentos anterior de lóbulo superior derecho y anterior del lóbulo inferior derecho, compatibles con trombos agudos. Tronco arteria pulmonar mide 25 mm. Aorta torácica de calibre normal. Arteria vertebral izquierda se origina directamente arco aórtico como variante. Corazón de tamaño normal, con adecuada relación ventricular. Pericardio fino. Superficies pleurales sin alteraciones. No se observan linfonodos mediastínicos aumentados de tamaño. Vía aérea principal permeable. No se observan focos de condensación ni nódulos sospechosos. Atelectasia subsegmentaria lingular. Algunas áreas de atrapamiento aéreo aisladas en lóbulo inferior derecho, inespecífico. Pequeña hernia de Bochdalek izquierda. No se observa lesiones óseas de aspecto agresivo.

Impresión:
Tromboembolismo pulmonar bisegmentario derecho, de aspecto agudo y sin signos de sobrecarga derecha.